TC de tórax
Hallazgos: Tráquea y bronquios principales permeables. Engrosamiento difuso de las paredes bronquiales, algunos bronquios lobares y distales presentan lumen arrosariado, como signo de remodelación de la vía aérea. Parénquima pulmonar poco insuflado, presentando fenómenos hipoventilatorios basales bilaterales. Engrosamiento liso de los septos interlobulillares y tenue opacidad en vidrio esmerilado difusa, posiblemente reflejando edema intersticial. No observo foco de condensación. Corazón y vasos mediastínicos de calibre normal. No observo adenopatías mediastínicas. No hay derrame pleural, ni pericárdico. Secuelas de fractura costal derecha. Una sonda enteral por esófago torácico con extremo dirigido hacia abdomen. Leve calcificación aórtica y coronaria.
Impresión: Signos de edema pulmonar intersticial. Enfermedad de la vía aérea caracterizada por engrosamiento parietal y signos de remodelación. Ateromatosis aórtica y coronaria.